Hallazgos:
Vía aérea principal permeable. Signos de disminución de volumen del lóbulo superior izquierdo. No se observan imágenes de condensación. Algunos nódulos pulmonares bilaterales calcificados, asociados a fenómenos de retracción del parénquima adyacente, de aspecto residual. Leve enfisema centrolobulillar pulmonar bilateral. No se observa derrame pleural. Grandes vasos mediastínicos de calibre normal, con algunas placas de ateroma parietales calcificadas aórticas, de superficie irregular en aorta descendente. Corazón de tamaño normal. Calcificaciones en arterias coronarias. Linfonodos mediastínicos de tamaño normal, algunos calcificados. Linfonodos supraclaviculares izquierdos levemente aumentados de tamaño hasta 10 mm. Imágenes hipodensas renales izquierdas, posiblemente quistes, la mayor de 32 mm.

Impresión:
Enfisema pulmonar leve. Linfonodos supraclaviculares izquierdos levemente aumentados de tamaño. Ateromatosis cálcica aórtica y de arterias coronarias, con placas de superficie irregular en aorta descendente.